Tomografía computada de tórax
Hallazgos: Vía aérea principal permeable, con secreciones en el lumen traqueal y bronquio fuente derecho. Focos de relleno alveolar peribroncovasculares bilaterales en segmentos apical y posterior del lóbulo superior derecho, língula, ambos lóbulos inferiores y escasos en lóbulo medio. Asocia engrosamiento de los septos. No se observa derrame pleural significativo. Pericardio fino, sin derrame. Grandes vasos mediastínicos de calibre conservado. Calcificaciones parietales aórticas y en troncos supraaórticos. Corazón de tamaño conservado. Calcificaciones coronarias. Pequeña adenopatía paratraqueal inferior derecha de 12 mm, sin cambios. Persisten las numerosas adenopatías supraclaviculares, axilares y retropectorales, algunas de las cuales han aumentado de tamaño, particularmente las axilares a derecha miden hasta 45 mm. Linfonodos paracardíacos bilaterales de hasta 7 mm Engrosamiento sinovial y de las partes blandas en relación a la articulación glenohumeral derecha, con algunas calcificaciones. Articulación glenohumeral izquierda visualizada parcialmente. Erosiones y tejido de densidad de partes blandas asociados a aumento de volumen en relación a las superficies articulares esternoclaviculares. Similares hallazgos se aprecian en la articulación manubrioesternal y en algunas esternocondrales. Imágenes osteolíticas en los cuerpos vertebrales cervicales inferiores, observándose parcialmente fusionados, lo que no ha variado significativamente.
Impresión: Focos de relleno alveolar multilobares de aspecto inflamatorio - infeccioso. Persisten las numerosas adenopatías axilares, retropectorales y paracardíacas bilaterales, algunas de las cuales han aumentado de tamaño, particularmente en la región axilar derecha. Hallazgos en esqueleto torácico según lo descrito, acordes con antecedentes de artropatía multifocal. Ateromatosis aortocoronaria y de vasos supraaórticos.